Hallazgos: Árbol traqueo-bronquial principal permeable. Dos pequeños divertículos traqueales de hasta 4 mm dependientes de la pared posterior a nivel infratiroideo. Pulmones adecuadamente insuflados, sin imágenes de condensación ni nódulos sospechosos. No se observa derrame pleural ni pericárdico. Corazón de tamaño normal. Grandes vasos mediastínicos de trayecto y calibre normales. No se observa adenopatías mediastínicas, hiliares ni axilares. Remanente tímico en mediastino anterior. Esqueleto torácico sin lesiones traumáticas ni destructivas.
Impresión: Examen sin evidencia de diseminación torácica.